TC de tórax
Antecedentes clínicos: Control cáncer de vesícula. Se compara con estudio del 29-12-18.
Impresión: Árbol traqueobronquial principal permeable. Leve dilatación bronquial basal derecha. No se observa focos de condensación ni han aparecido nódulos pulmonares de aspecto sospechoso. Opacidades reticulares periféricas de predominio basal, asociado a escasas bronquiolectasias por tracción, con vidrio esmerilado y osificaciones dendriformes, que predomina en las bases pulmonares, sin panalización, no presenta cambios respecto estudio previo. Enfisema paraseptal leve, sin cambios. Sin derrame pleural. Dilatación de la aorta ascendente y del arco aórtico, mide hasta 43 mm. El tronco arterial pulmonar es de diámetro normal. No han aparecido linfonodos mayores de 10 mm en el mediastino. Corazón de tamaño normal, sin derrame pericárdico. Esqueleto óseo torácico sin lesiones de aspecto agresivo. Lesión esclerótica del 4º arco costal anterior izquierdo, sin cambios, probablemente corresponda a foco enostosis. Impresión: Examen sin evidencia diseminación torácica de primario conocido. Enfermedad pulmonar difusa con patrón indeterminado para UIP, estable. Leve enfisema pulmonar. Dilatación de la aorta ascendente y arco aórtico sin variaciones significativas.